TC de tórax

Hallazgos:
Vía aérea principal permeable. No se identifican focos de condensación. Nódulo de 4 mm en el segmento anterior del lóbulo superior derecho, inespecífico (imagen 47). Nódulo de 4 mm en el segmento posterior del lóbulo superior derecho, inespecífico (imagen 53). No se identifica derrame ni engrosamientos pleurales. Corazón de tamaño normal. Grandes vasos del mediastino de calibre normal. No se identifican adenopatías del mediastino. Espondilosis dorsal. No se identifican lesiones óseas destructivas.

Impresión diagnóstica:
Pequeños nódulos pulmonares de naturaleza indeterminada.